TC DE TÓRAX

HALLAZGOS:
Árbol tráqueo-bronquial principal permeable, con paredes engrosadas, mayor a izquierda. Nódulos centrolobulillares en el lóbulo inferior izquierdo, algunos con distribución de árbol en brote, asociados a un foco de condensación en el segmento basal posterior. Moderado enfisema centrolobulillar y paraseptal, de predominio de los lóbulos superiores. Derrame pleural laminar izquierdo. No se observa nódulos pulmonares sospechosos. Grandes vasos mediastínicos de calibre normal. Placas de ateroma calcificadas en arco aórtico, arterias coronarias, arterias subclavias y aorta abdominal. Aorta descendente elongada. Imagen hipodensa excéntrica en el lumen de la vena yugular interna izquierda, que pudiera corresponder a trombo o a artefacto por flujo. No se observa linfonodos mediastínicos aumentados de tamaño. Corazón de tamaño normal. Cambios degenerativos de la columna dorsal multisegmentarios.

IMPRESIÓN DIAGNÓSTICA:
Hallazgos compatibles con neumonia del lóbulo inferior izquierdo asociada derrame pleural laminar. Moderado enfisema pulmonar. Ateromatosis calcificada aorto-coronaria.